Hallazgos:
Grandes vasos mediastínicos de trayecto normal. Leve dilatación de la aorta ascendente hasta 42 mm. Ateromatosis cálcica de aorta y arterias coronarias. Pulmones adecuadamente insuflados, sin imágenes de condensación. Nódulo sólido de 4 mm en el segmento apical del lóbulo superior derecho. Nódulo calcificado de 2 mm, también en el segmento apical del lóbulo superior derecho. Nódulo subpleural de 5 mm en el segmento lateral del lóbulo inferior derecho, de características benignas. No se observa linfonodos mediastínicos aumentados de tamaño. No se observa derrame pleural ni neumotórax. Corazón aumentado de tamaño a expensas principalmente del VI. Sutura de esternotomía continua. Cambios post cirugía de revascularización miocárdica.

Impresión:
Nódulo pulmonar en el segmento lateral del lóbulo inferior derecho, de características indeterminadas. Cardiomegalia. Leve dilatación de la aorta ascendente.